Descripción de hallazgos: Atelectasia del lóbulo inferior derecho y lóbulo medio, quedando solo insuflado el segmento basal anterior del lóbulo inferior derecho y el segmento anterior y apical del lóbulo superior derecho. A izquierda árbol bronquial permeable. Grandes vasos mediastínicos con desplazamiento a izquierda, de calibre normal. Vena cava inferior disminuida de calibre por compresión extrínseca. Pulmones presentan múltiples nodulaciones de distribución azarosa y diferentes tamaños, la mayor visible de 11 mm de diámetro mayor en el segmento anterior del lóbulo superior derecho. Extenso derrame pleural derecho, asociado a atelectasia pasiva de los lóbulos ya descritos y presencia de múltiples nodulaciones y masas pleurales, que ocupan principalmente la región inferior. Masa cervical izquierda de las mismas características de 34 mm de diámetro mayor y otras adenopatías de menor tamaño. Adenopatía mediastínica subcarinal de 30 mm, paracardiacas, cadena mamaria derecha. Corazón de tamaño normal. Esqueleto toracico sin alteraciones. Bocio izquierdo nodular.
Impresión: Metástasis pulmonares. Metástasis pleurales derechas. Extenso derrame pleural asociado a atelectasia del lóbulo inferior derecho y lóbulo medio. Adenopatías mediastínicas y cervicales.